TC DE TÓRAX
HALLAZGOS: Vía aérea principal permeable. Escasas secreciones en bronquio fuente derecho. No se observan imágenes de condensación ni nódulos mayores de 5 mm. Pequeño nódulo calcificado (imagen 174) en lóbulo inferior derecho, benigno. Grandes vasos mediastínicos de calibre y trayecto conservados. Corazón de tamaño normal. Pericardio y superficie pleural sin alteraciones. No se observa adenopatías mediastínicas. En relación a la pared lateral derecha del tercio proximal del esófago, a la altura del cayado aórtico, se observa un nódulo con densidad partes blandas y algunas calcificaciones gruesas, parcialmente delimitado, que determina compresión del lumen esofágico, de aproximadamente 36 x 27 mm, no presenta alteraciones del tejido adiposo circundante y no es posible precisar si se ubica dentro de la pared del esófago o adyacente a ésta. Esqueleto torácico sin lesiones de aspecto agresivo. Pequeño nódulo tiroideo izquierdo hipodenso de 4 mm.
IMPRESIÓN DIAGNÓSTICA: Nódulo con densidad partes blandas del esófago proximal, de naturaleza indeterminada.